Tomografía computada de tórax

Descripción de hallazgos:
Árbol traqueo-bronquial principal permeable, con presencia de algunos tapones mucosos en los bronquios segmentarios basales izquierdos. Pulmones adecuadamente insuflados. Focos de condensación y vidrio esmerilado en língula y en segmentos basales del lóbulo inferior izquierdo, más confluentes en el segmento basal lateral, asociado a leve derrame pleural ipsilateral. Nódulo de 3 mm de diámetro en el segmento superior del lóbulo inferior derecho (imagen 197), de aspecto indeterminado. Bandas atelectásicas bibasales. No se observan nódulos sospechosos mayores con milímetros. No se observa derrame pleural derecho Corazón de tamaño normal. Sin signos de derrame pericárdico significativo. Grandes vasos mediastínicos de trayecto y calibre normales. No se observan linfonodos mediastínicos aumentados de tamaño. Esqueleto torácico sin lesiones traumáticas ni infiltrativas evidentes.

Impresión:
Focos de condensación y vidrio esmerilado en língula y segmentos basales del lóbulo inferior izquierda, asociado a leve derrame pleural izquierdo. Bandas atelectásicas bibasales.